TC de tórax
Antecedentes clínicos: Enfermedad mixta del tejido conectivo. Obs enfermedad pulmonar difusa.
Hallazgos: Tráquea y bronquios permeables. No se observan focos de condensación ni signos enfermedad intersticial. No se identifican nódulos sospechosos. Superficies pleurales normales, sin engrosamientos o derrame. Aorta torácica y arteria pulmonar de calibre conservado. El tronco de la arteria pulmonar mide 27 mm. Relación aorta/arteria pulmonar mayor de 1. Corazón de tamaño normal. No se observan adenopatías hiliares o mediastínicas. Esófago de tamaño normal.
Impresión: Examen sin hallazgos sugerentes enfermedad intersticial.